TC DE TÓRAX
DESCRIPCIÓN DE HALLAZGOS: Vía aérea principal permeable, con algunas secreciones en la tráquea. No se observa focos de condensación ni nódulos pulmonares sospechosos. Grandes vasos mediastínicos de calibre normal, permeables, con placas de ateroma calcificadas parietales aórticas en troncos supraaórticos. Corazón globalmente aumentado de tamaño. No se observa derrame pericárdico. Calcificaciones coronarias. Linfonodos mediastínicos de tamaño normal. No se observa derrame pleural. Superficie pleural lisa. Esqueleto torácico sin lesiones destructivas. Pequeña hernia diafragmática posterior derecha con contenido adiposo.
IMPRESIÓN DIAGNÓSTICA: Ateromatosis aortocoronaria. Cardiomegalia.